Hallazgos:
Vía aérea central permeable, de calibre conservado. Leve enfisema pulmonar de distribución centro lobulillar en los lóbulos superiores. En el segmento lingular superior hay una lesión pulmonar quística, mide 4.5 cm. y presenta estructuras plegadas en su interior en forma de membranas, consignar que el aspecto más craneal de la lesión se comunica con bronco subsegmentario, hacia distal hay atelectasia del pulmón adyacente. Pequeño foco en vidrio esmerilado, de aspecto inflamatorio en el lóbulo superior derecho. Adenopatía de 6 mm. en el hilio pulmonar izquierdo.

Impresión:
Quistes hidatídico comunicado a la vía aérea en la língula. Pequeño foco inflamatorio en lóbulo superior derecho. Adenopatías reactivas en el hilio pulmonar izquierdo.